Hallazgos: Árbol tráqueo-bronquial principal permeable, con algunas secreciones mucosas en bronquio fuente derecho. Áreas focales de retículo intralobulillar en la región medial del lóbulo inferior derecho y la periferia del língula, junto a bronquielectasias por tracción, que están presentes en cortes de tomografía computada de abdomen del 2015. Han aparecido áreas similares en la periferia del lóbulo medio y del segmento basal anterior del lóbulo inferior derecho. En los segmentos basal lateral y posterior del LII se observa pequeñas densidades centrolobulillares vidrio esmerilado e impactaciones mucosas periféricas. No se observa nódulos pulmonares sospechosos. Pleura sin alteraciones. Corazón de tamaño normal. Pericardio sin alteraciones. Grandes vasos mediastínicos de trayecto y calibre normal. No se observa linfonodos mediastínicos aumentados de tamaño. Esqueleto óseo sin lesiones infiltrativas.
Impresión: Pequeñas densidades nodulares centrolobulillares en el lóbulo inferior izquierdo, de aspecto inflamatorio. Focos de fibrosis pulmonar bibasales, según lo descrito.